TOMOGRAFÍA COMPUTADA DE TÓRAX
HALLAZGOS: Tráquea y bronquios principales permeables. No se observan condensaciones pulmonares. Nódulo de 11 mm en el segmento superior del lóbulo inferior izquierdo (imagen 115), sin cambios. Nódulo de 3 mm en el segmento basal posterior del lóbulo inferior derecho (imagen 181), sin cambios. Nódulos en vidrio esmerilado de forma irregular en el lóbulo superior derecho, de 3 y 4 mm (imagen 68) no evidentes en estudio previo, posiblemente inflamatorios. Pleura y pericardio sin alteraciones. Corazón de tamaño normal. Grandes vasos mediastínicos de trayecto y calibre normales. Linfonodos mediastínicos de hasta 10 mm, sin cambios significativos. Esqueleto torácico sin lesiones óseas destructivas. Catéter venoso central con reservorio en hemitórax superior derecho y extremo distal en aurícula derecha.
IMPRESIÓN: Nódulos pulmonares sólidos sin cambios significativos. Dos pequeños nódulos sub sólidos en lóbulo superior derecho no evidentes en estudio previo, que pueden ser de origen inflamatorio.